Tomografía computada de tórax
Hallazgos: Endotraqueal in situ, con su extremo distal a 11 mm de la carina y con extremo distal a nivel del origen del bronquio principal izquierdo. Grandes vasos mediastínicos de trayecto y calibre normal. Derrame pleural bilateral moderado. Focos de condensación atelectasico bibasales. Opacidades parcheadas de relleno alveolar, bilaterales y difusas confluentes, algunas en vidrio esmerilado Disminución de volumen del lóbulo inferior derecho. No se observa linfonodos mediastínicos aumentados de tamaño. Aorta ascendente de hasta 42 mm de diámetro. Corazón aumentado de tamaño, derrame pericárdico. Prótesis valvular aórtica. Sonda enteral avanzada hacia el abdomen. Cambios degenerativos de la columna dorsal.
Impresión: Focos de condensación pulmonar bilateral que pueden estar en contexto de cuadro infeccioso. El aumento de la densidad en vidrio esmerilado de patrón parchado impresiona corresponder a congestión pulmonar Derrame pleural bilateral asociado a focos de condensación atelectasica bibasales. Atelectasia de lóbulo inferior derecho. Cardiomegalia. Derrame pericardico.